INFORME DE TC DE TÓRAX

HALLAZGOS:
Examen con artefacto de movimiento respiratorio e hipoinsuflación por condiciones de la paciente. Se logra adecuada opacificación de la arteria pulmonar y sus ramas segmentarias. No se observan defectos de llene en el árbol arterial pulmonar compatibles con trombos. Tronco de la arteria pulmonar de 26 mm de diámetro. Cámaras cardiacas de tamaño conservado, con relación VD/VI < 1. Grandes vasos de calibre normal. Placas ateromatosas aórticas hipodensas en arco y porción descendente, con escasa calcificaciones. Pequeña placa calcificada en arteria subclavia derecha. Vasos carótidas comunes tortuosos. No se observan linfonodos mediastínicos mayores de 10 mm. Pericardio sin alteraciones. Mínimo derrame pleural derecho. Árbol traquebronquial principal permeable. Evaluación del parénquima pulmonar limitada, no identificando imágenes de condensación ni nódulos sospechosos mayores de 5 mm. Tenues opacidades en vidrio esmerilado hacia las bases en porciones declives, posiblemente por hipoinsuflación. Atelectasias bibasales. Esqueleto torácico sin lesiones infiltrativas evidentes. Cambios degenerativos en columna dorsal.

IMPRESIÓN:
Examen sin evidencias de tromboembolismo pulmonar. Derrame pleural derecho laminar. Ateromatosis aórtica y de vasos supraaórticos.